Hallazgos:
Árbol tráqueo-bronquial principal permeable. Grandes vasos mediastínicos de trayecto y calibre normal. Pulmones sin imágenes de condensación. Enfisema centrolobulillar leve. Presenta áreas de disminución de la atenuación, asociadas a leve dilatación bronquial de predominio en base pulmonar izquierda que podría estar determinada por bronquiolitis constrictiva, probablemente secuelar. Se observan nódulos acinares de predominio apical que pueden estar en contexto de bronquiolitis asociada a tabaquismo. Se observa engrosamiento pleural focal, apical derecho sin cambios respecto a estudio previo. No se observa derrame pleural. No se observa linfonodos mediastínicos aumentados de tamaño. Corazón de tamaño normal. Aorta calcificada.

Impresión:
Secuelas de un proceso pulmonar antiguo en el LII. (bronquiolitis constrictiva) Signos de bronquiolitis respiratoria.